TOMOGRAFÍA COMPUTADA DE TÓRAX

HALLAZGOS:
Examen técnicamente adecuado, con buena opacificación de la arteria pulmonar y sus ramas. No se observan defectos de llene en el árbol arterial pulmonar compatibles con trombos. Tronco de la arteria pulmonar de 24 mm de diámetro. Cámaras cardiacas de tamaño conservado, con relación VD/VI < 1. Grandes vasos mediastínicos sin alteraciones. No se observan linfonodos mediastínicos aumentados de tamaño. Superficies pleurales y pericardio sin alteraciones. Árbol traqueo-bronquial principal permeable. Opacidades en vidrio esmerilado difusas en ambos campos pulmonares, de predominio centrales. Leve enfisema paraseptal de predominio anterior. No se observan nódulos mayores de 4 mm. Leve derrame pleural bilateral. Secuela de fracturas costales bilaterales. Acuñamiento anterior de cuerpo vertebral T11 sugerente de fractura osteoporótica. Material de osteosíntesis humeral derecho.

IMPRESIÓN:
Examen sin evidencias de tromboembolia. Opacidades pulmonares en vidrio esmerilado bilaterales de carácter inespecifico. En el diagnóstico diferencial considerar infección oportunista v/s hemorragia alveolar. Leve derrame pelural bilateral. Acuñamiento anterior de cuerpo vertebral T11 y secuelas de fracturas costales bilaterales.